TC DE TÓRAX

DESCRIPCIÓN DE HALLAZGOS:
Árbol tráqueo-bronquial principal permeable. Pulmones bien insuflados, sin imágenes de condensación. Nódulos pulmonares bilaterales, el mayor de ellos parcialmente calcificado en el segmento lateral del lóbulo medio, mide 5 mm. Pequeño quiste enfisematoso de 7 mm en el lóbulo inferior izquierdo. Grandes vasos mediastínicos de trayecto y calibre normal. Placas de ateroma calcificado aorto-coronario y de vaso supraaórtico. No se observa derrame pleural ni derrame pericárdico. No se observa linfonodos mediastínicos aumentados de tamaño. Corazón de tamaño normal. Cambios degenerativos multisegmentarios de columna dorsal. Nódulo tiroideo derecho de 7 mm con una pequeña calcificación en su espesor.

IMPRESIÓN:
Nódulos pulmonares bilaterales de naturaleza indeterminada. Nódulo tiroideo derecho. Ateromatosis aorto-coronaria.